INFORME DE TC DE TÓRAX

HALLAZGOS:
Pulmones de volumen conservado. Se comparan los siguientes nódulos: SEGMENTO 15/01/2099 13/12/2011 Superior del lóbulo inferior derecho. paracisural 4 mm (poligonal) 4 mm Basal lateral del lóbulo inferior derecho 3,4 mm 3,4 mm Basal lateral del lóbulo inferior izquierdo. 4,5 mm 3,3 mm Lóbulo medio 7 mm (plano) 6,8 mm El árbol tráqueo-bronquial se observa permeable. No observo linfonodos mediastínicos aumentados de tamaño. Corazón de tamaño normal. No observo derrame pericárdico. No observo derrame pleural.

IMPRESIÓN DIAGNÓSTICA:
Pequeños nódulos pulmonares de naturaleza indeterminada en los segmentos mencionados, sin cambios significativos en 2 años de seguimiento.